Informe de TC de tórax
Hallazgos: Vía aérea principal permeable. No se observa focos de condensación ni nódulos de carácter sospechoso. Superficies pleurales y pericardio sin alteraciones. Corazón de tamaño normal. Grandes vasos mediastínicos de trayecto y calibre normales. Pequeña placa calcificada en la arteria subclavia derecha, ya presente en estudio previo. No se observa linfonodos mediastínicos aumentados de tamaño. Esqueleto torácico sin lesiones destructivas.
Impresión diagnóstica: Examen sin hallazgos patológicos.